Tomografía computada de tórax
Descripción de hallazgos: Árbol traqueo-bronquial principal permeable. Pulmones sin imágenes de condensación. Persisten múltiples nódulos pulmonares bilaterales, de hasta 5 mm, que no han variado en forma significativa su tamaño ni número. Superficies pleurales sin alteraciones. Corazón de tamaño normal. Leve derrame pericárdico. Grandes vasos mediastínicos de trayecto y calibre normales. No se observan linfonodos mediastínicos aumentados de tamaño. Esqueleto torácico sin lesiones destructivas.
Impresión diagnóstica: Control de nódulos pulmonares bilaterales, los que no han variado en número ni tamaño. Leve derrame pericárdico.